Tomografía computada de tórax

Hallazgos:
Se obtiene contraste adecuado de la arteria pulmonar y sus ramas. No se observa defectos de llene sugerentes de trombos hasta ramas segmentarias Derrame pleural derecho de moderada cuantía. Atelectasia pasiva del parénquima pulmonar del lóbulo inferior derecho, adyacente al derrame pleural. Neumotórax laminar a derecha. Escaso líquido acumulado en mediastino anterior (antecedente de cirugía cardíaca reciente). Se observa pequeña burbuja de gas en el espesor de este líquido en mediastino anterior. Suturas metálicas en relación a esternotomía media. Cámaras cardíacas de tamaño dentro de lo normal. Protésis valvular mitral.